TC de tórax

Hallazgos:
Vía aérea principal permeable. Foco de condensación que compromete principalmente el segmento superior del lóbulo inferior izquierdo. Pequeñas densidades nodulares menores de 3 mm periféricas en los lóbulos superiores. No se observa derrame pleural. Corazón de tamaño normal. Calcificaciones en arterias coronarias. Grandes vasos mediastínicos de trayecto y calibre normales, con placas de ateroma calcificadas aórticas. No se observa linfonodos mediastínicos aumentados de tamaño. Nódulos tiroideos bilaterales, algunos de ellos con calcificaciones. Marcapaso en región pectoral izquierda con electrodos continuos con extremos en aurícula y ventrículo derechos. Imagen nodular lobulada, con densidad líquida en relación con la cola del páncreas, que mide aproximadamente 32 mm.

Impresión diagnóstica:
Foco de condensación del lóbulo inferior izquierdo sugerente de neumonia. Ateromatosis aórtica y de arterias coronarias. Lesión de aspecto quístico en la cola pancreática. Se sugiere estudio dirigido. Bocio nodular.